Tomografía computada de tórax

Descripción de hallazgos:
Árbol tráqueo bronquial principal permeable. No se observa focos de condensación. Banda cicatricial del segmento superior del lóbulo inferior derecho, sin cambios respecto a previos. Los nódulos ya conocidos en el lóbulo superior derecho y en el segmento lateral del lóbulo inferior izquierdo mantienen similar tamaño. No han aparecido nuevos nódulos. Superficies pleurales y pericardio sin alteraciones. Corazón de tamaño levemente aumentado, por crecimiento de las aurículas. Calcificaciones en arterias coronarias. Grandes vasos mediastínicos de trayecto y calibre conservados. El tronco de la arteria pulmonar mide 27 mm. Placas de ateroma parcialmente calcificadas aórticas y en troncos supraaórticos. No se observa linfonodos mediastínicos aumentados de tamaño. Esqueleto torácico sin lesiones destructivas evidentes. Estabilidad de los hemangiomas descritos en estudio previo. Cambios degenerativos multisegmentarios. Anterolistesis leve de L1 sobre L2. Nódulos tiroideos bilaterales, similares a previo. Pequeña hernia hiatal por deslizamiento.

Impresión:
Nódulos pulmonares, sin variaciones respecto de estudio previo. Resto del estudio sin cambios.